INFORME DE TC DE TÓRAX
DESCRIPCIÓN DE HALLAZGOS: Árbol traqueo-bronquial principal permeable. Bronquiectasias cilíndricas en la língula, con atelectasia asociada. Pulmones sin imágenes de condensación ni nódulos sospechosos. Superficies pleurales y pericardio sin alteraciones. Corazón de tamaño normal. Calcificaciones coronarias. Grandes vasos mediastínicos de trayecto y calibre normales. Algunas placas ateromatosas calcificadas en el cayado aórtico y subclavia derecha. No se observa linfonodos mediastínicos aumentados de tamaño. Calcificaciones puntiformes mamarias bilaterales y pequeño nódulo sólido de 6 mm mamario izquierdo. Esqueleto torácico sin lesiones. Hernia hiatal por deslizamiento.
IMPRESIÓN: Bronquiectasias lingulares. Ateromatosis aortocoronaria. Hernia hiatal.